Hallazgos:
Árbol traqueo-bronquial principal permeable. No se observan imágenes de condensación. Nódulo de 4 mm en lóbulo superior derecho, sin cambios (imagen 96). Nódulo de 8 mm en el segmento medial del lóbulo medio, sin cambios (imagen 208). Superficies pleurales y pericardio sin alteraciones. Corazón de tamaño normal. Aorta y arteria pulmonar de trayecto y calibre conservados. Placas calcificadas parietales en las arterias aorta torácica, arterias coronarias, tronco braquiocefálico derecho y subclavia izquierda. No se observan linfonodos mediastínicos aumentados de tamaño. Esqueleto torácico sin lesiones traumáticas ni infiltrativas evidentes.

Impresión diagnóstica:
Control de cáncer gástrico sin evidencias de diseminación intratorácica. Nódulos pulmonares de aspecto benigno, sin cambios. Ateromatosis aórtica, coronaria y vasos supraórticos.